Tomografía computada de tórax

Descripción de hallazgos:
Árbol traqueo-bronquial principal permeable. Escasas imágenes de enfisema. Nódulos pulmonares bilaterales (al menos 10) de distintos tamaños, el mayor de ellos ubicado del LSI de 22 mm (imagen 66). Opacidades reticulares bibasales asociado a dilatación bronquial. Superficies pleurales y pericardio sin alteraciones. Corazón de tamaño normal. Grandes vasos mediastínicos de trayecto y calibre normales. Tronco de la arteria pulmonar mide 29 mm de diámetro mayor. Ateromatosis cálcica arteria braquiocefálica No se observan linfonodos mediastínicos aumentados de tamaño. Calcificación de linfonodos subcarinal e hiliar derecha Esqueleto torácico sin lesiones traumáticas ni infiltrativas evidentes. Escoliosis en el decúbito de convexidad a derecha. Espondilosis anterior multisegmentarios Imágenes nodulares hiipodensos en ambos lóbulos tiroideos, la mayor de 11.5 mm en el lóbulo tiroideo derecho

Impresión diagnóstica:
Nódulos pulmonares sólidos bilaterales compatibles con metástasis. Leve enfisema pulmonar. Ateromatosis cálcica vasos supraaórticos Nódulos tiroideos.